Informe de TC de tórax

Hallazgos:
Árbol traqueo-bronquial principal permeable. Secreciones en la tráquea. Engrosamiento bronquial bilateral de predominio basal de impactación mucosa de la vía aérea. Atelectasia parcial del lóbulo medio, con broncograma aéreo, sin un factor obstructivo central visible Opacidades en vidrio esmerilado parcheadas, de distribución peribroncovascular que comprometen el lóbulo superior derecho, y en menor medida el segmento apical del lóbulo inferior derecho. No se observan nódulos sospechosos. Superficies pleurales y pericardio sin alteraciones. Corazón de tamaño normal. Grandes vasos mediastínicos de trayecto y calibre normal. No se observa linfonodos mediastínicos aumentados de tamaño. Esqueleto torácico sin lesiones traumáticas ni destructivas.

Impresión:
Signos inflamatorios bronquiales Atelectasia parcial del lóbulo medio. Opacidades pulmonares en vidrio esmerilado parcheadas derechas, de aspecto inflamatorio.